HALLAZGOS: Han aparecido 8 nódulos en el pulmón izquierdo y 2 en el pulmón derecho. El de mayor tamaño se ubica en el lóbulo inferior izquierdo segmento basal lateral y mide aproximadamente 13 cm. de diámetro. En ambos hemitórax apareció también algunas zonas de engrosamiento pleural nodular pequeñas. El árbol tráqueo bronquial principal se observa permeable.